TOMOGRAFÍA COMPUTADA DE TÓRAX

HALLAZGOS:
Traquea y bronquios principales permeables. Enfisema centrolobulillar y paraseptal, predominantemente en los lóbulos superiores y con mayor compromiso a derecha. Bulas superiores de hasta 3 cm. Banda cicatricial en el LSD. Superficies pleurales lisas, sin derrame. Grandes vasos mediastinicos de trayecto y calibre conservado. Corazon de tamaño normal. Pericardio sin alteraciones. Placas de ateroma calcificadas en aorta torácica, ramas supraaorticas y arterias coronarias. Linfonodos mediastínicos e hiliares de tamaño normal. Masa sólida subcarinal, en íntima relación con la pared del esófago que se asocia a pérdida de definición del lúmen y la pared a este nivel, de aproximadamente 4 cm de diámetro, que se extiende hasta el parénquima pulmonar en esta zona .Contacta la pared de la aorta descendente y desplaza hacia anterior la pared posterior de la aurícula izquierda, sin plano de clivaje con estas estructuras.

IMPRESIÓN DIAGNÓSTICA:
Masa en el mediastino posterior que impresiona depender de la pared esofágica. Enfisema pulmonar.